TC de tórax
Hallazgos: Tubo traqueal con su extremo distal a 30 mm de la carina. Árbol traqueo bronquial principal permeable. Imágenes parchadas en vidrio esmerilado, hacia los segmentos basales de manera bilateral, asociado a atelectasia y condensación en ambos lóbulos inferiores y parcial del lóbulo medio. Los focos de condensación han disminuido al comparar con estudio anterior del 10 de abril. En el LID se observa un foco hipodenso sugerente de necrosis. Derrame pleural bilateral leve con contorno convexo que sugiere tabicación en el lado izquierdo. Corazón de tamaño aumentado a expensas de las cavidades auriculares. Pericardio sin alteraciones. El tronco de la arteria pulmonar mide 33 mm. La raíz de la aorta mide 32 mm. Catéter venoso yugular derecho con su extremo distal en aurícula derecha. Disminución de calibre de la vena yugular derecha ¿Trombosis? Linfonodos aumentados de tamaño en relación paratraqueal derecha y a nivel de la ventana aortopulmonar. Sonda naso - gástrica con su extremo distal a nivel de cuerpo gástrico. Pequeños nódulos hipodensos en relación a ambos lóbulos tiroideos.
Impresión diagnóstica: Condensación y atelectasia de ambos lóbulos inferiores y del lóbulo medio, menor que en estudio previo. Pequeño foco de necrosis en el LID. Derrame pleural bilateral leve, con algunos signos que sugieren tabicación a izquierda. Cardiomegalia.